Descripción de hallazgos:
Tráquea y bronquios principales permeales. En el parénquima pulmonar se observa compromiso difuso caracterizado por opacidades en vidrio esmerilado que predominan en los lóbulos superiores, con respeto relativo de la periferia. Focos de relleno alveolar asociados a disminución de volumen en ambos lóbulos inferiores. Algunos nódulos no calcificados menores de 5 mm. en ambos campos pulmonares. No se observa adenopatías mediastínicas, hay linfonodos hiliares bilaterales de hasta 8 mm., linfonodo calcificado del hilio derecho. Derrame pleural bilateral de leve cuantía. Aorta torácica y arteria pulmonar de calibre normal. Calcificaciones finas en arterias coronarias. Corazón de tamaño normal. Derrame pericárdico laminar. Esófago torácico de características tomográficas normales.

Impresión:
Sin evidencias de adenopatías mediastínicas. El compromiso pulmonar descrito pudiera corresponder a neumonía por germen oportunista. Derrame pleural bilateral leve.